Descripción de hallazgos:
Examen técnicamente adecuado con buena opacificación de arterias pulmonares y sus ramas. No se observan defectos de llene en el árbol arterial pulmonar compatibles con trombos. Tronco de arteria pulmonar de 15 mm de diámetro. Cámaras cardíacas de tamaño conservado, con relación VD/VI menor a 1. Grandes vasos mediastínicos de calibre conservado. Pequeñas placas parietales calcificadas en el arco aórtico. No se visualiza la arteria vertebral izquierda. Superficies pleurales y pericardio sin alteraciones. Nódulo sólido de contornos lobulados de 12 mm de diámetro en el segmento basal posterior del lóbulo inferior derecho, que contacta discretamente la pleura. Nódulos de entre 3 y 6 mm en segmento basal lateral del lóbulo inferior derecho (imagen 226), basal lateral del lóbulo inferior izquierdo (imagen 176), lóbulo superior derecho (imagen 105) y en segmento basal posterior de lóbulo inferior derecho (imagen 203). Vía aérea central principal permeable. Secreciones en bronquio fuente derecho y pequeñas bronquiectasias cilíndricas en la periferia del lóbulo inferior derecho. Enfisema centrolobulillar leve. Bandas atelectásicas en la língula y en ambas bases. No se observan linfonodos mediastínicos aumentado de tamaño. No se identifican lesiones óseas destructivas en el esqueleto torácico. Acuñamiento anterior del cuerpo vertebral de T5. Secuela de fractura consolidada del 2º arco costal anterior izquierdo.

Impresión diagnóstica:
Estudio sin evidencia de tromboembolismo pulmonar. Nódulos pulmonares bilaterales, con uno de mayor tamaño en lóbulo inferior derecho de aspecto sospechoso de metástasis. Enfisema pulmonar leve. Leve ateromatosis aórtica.